TC de tórax

Hallazgos:
Árbol traqueo-bronquial principal permeable. Pulmones adecuadamente insuflados. Leve disminución de tamaño y cantidad de los nódulos pulmonares conocidos, persistiendo algunos con tenue halo en vidrio esmerilado. Resolución de la mayoría de los nódulos con cavitaciones aéreas. No se observa derrame pleural ni neumotórax. Corazón de tamaño normal. No se identifica derrame pericárdico. Grandes vasos mediastínicos de trayecto y calibre normal. Ateromatosis cálcica aórtica. No se observan linfonodos mediastínicos ni axilares aumentados de tamaño. Esqueleto torácico sin lesiones infiltrativas ni traumáticas evidentes. Espondilosis dorsal.

Impresión:
Disminución de tamaño y número de los nódulos pulmonares. Ateromatosis aórtica.